Tomografía computada de tórax
Hallazgos: Aorta torácica de calibre y trayecto conservados en todos sus segmentos. En particular no se indetifican dilataciones aneurismáticas, hematoma intramurales ni flap de disección.Como variante anatómica se observa que la arteria carótida común izquierda se origina del tronco braquiocefálico derecho. Tronco de la arteria pulmonar de 31 mm de diámetro. Resto de grandes vasos mediastínicos sin alteraciones. Corazón de tamaño normal. Linfonodos mediastínicos de tamaño normal. No se observa derrame pleural. Pericardio sin alteraciones. Árbol traqueo-bronquial principal permeable. No se observan imágenes de condensación. Se identifican cuatro nódulos sólidos menores de 3 mm en el segmento lateral del lóbulo medio (imagen 113 y 121). Nódulo cisural a derecha con aspecto de linfonodo. Nódulo sólido de 3 mm en el segmento basal anteromedial (Imagen 112). Se identifica un segundo nódulo a izquierda de 2 mm ubicado en anterior del lóbulo superior izquierdo (imagen 84). Esqueleto torácico sin lesiones. Nefrolitiasis no obstructiva a izquierda. Cicatriz renal izquierda.
Impresión: Examen sin evidencias de Síndrome aórtico agudo. Aumento del calibre del tronco de la arteria pulmonar, lo que puede estar en contexto de hipertensión pulmonar. Nódulos pulmonares bilaterales, de naturaleza indeterminada. Nefrolitiasis no obstructiva a izquierda.Cicatriz renal izquierda.